Informe de TC de tórax
Hallazgos: Tráquea y bronquios principales permeables. Grandes vasos mediastínicos de trayecto y calibre normal. Nódulo central de 12 mm de diámetro en el lóbulo inferior izquierdo, sin cambios significativos con respecto a examen previo (imagen 108). Ha aparecido pequeño nódulo periférico de 3 mm en el lóbulo superior izquierdo (imagen 67) No se observa derrame pleural. No se observa linfonodos mediastínicos aumentados de tamaño. Catéter de quimioterapia con su extremo distal en vena cava superior. Corazón de tamaño normal.
Impresión diagnóstica: Nodulo pulmonar solido del lobulo inferior izquierdo estable en tamaño. Nodulo periferico de aparicion reciente en lóbulo superior izquierdo.